Informe de TC de tórax
Descripción de hallazgos: Árbol tráqueo-bronquial principal permeable. Tapones mucosos periféricos. No se observan imágenes de condensación. Nódulos pulmonares sólidos bilaterales de similar número y mayor tamaño respecto estudio previo. A modo de ejemplo, el nódulo subpleural del segmento basal lateral del LID (imagen 227) mide 12 mm y antes medía 9 mm y otro ubicado en segmento lateral del lóbulo medio, mide actualmente 14 mm y antes medía 12 mm. Superficies pleurales y pericardio sin alteraciones. Corazón de tamaño normal. Grandes vasos mediastínicos de trayecto y calibre normales. Ateromatosis cálcica aortocoronaria y de vasos supraaórticos. Adenopatía paratraqueal inferior derecha y subcarinal estables. No han aparecido lesiones de carácter agresivo en el esqueleto torácico. Alambres de esternotomía bien alineados y continuos. Cambios degenerativos de la columna dorsal.
Impresión: Progresión en el tamaño de los nódulos pulmonares metastásicos. Resto del examen sin cambios significativos que consignar.